TC de tórax

Hallazgos:
Árbol traqueo-bronquial principal permeable. Leve enfisema paraseptal de predominio en regiones apicales, sin cambios. Atelectasias subsegmentarias axial posterior derecha y lingular inferior. Múltiples nódulos pulmonares sólidos bilaterales, la mayoría presentan estabilidad con respecto a su tamaño. El nódulo del lóbulo inferior derecho actualmente tiene un diámetro de 6 mm, lo que representa un leve crecimiento con respecto al estudio precedente. No han aparecido nuevos nódulos. No se observa focos de condensación Superficies pleurales sin alteraciones. No se observa derrame pleural. Corazón de tamaño normal. Pericardio sin alteraciones. Grandes vasos mediastínicos de trayecto y calibre conservado. Ateromatosis aortocoronaria No se identifican linfonodos mediastínicos aumentados de tamaño. No se observa lesiones óseas traumáticas ni destructivas en el esqueleto óseo torácico.

Impresión:
Nódulo del lóbulo inferior derecho de leve mayor tamaño con respecto a estudio previo. Nódulos pulmonares bilaterales múltiples, estables. Leve enfisema pulmonar. Ateromatosis aortocoronaria.